INFORME DE TC DE TÓRAX

DESCRIPCIÓN DE HALLAZGOS:
Árbol traqueo-bronquial principal permeable. Pequeño divertículo traqueal derecho y calcificación de la tráquea superior. No se observa nódulos sospechosos. Atelectasia lineal basal izquierda. Superficies pleurales y pericardio sin alteraciones. Corazón de tamaño normal. Leve cantidad líquido pericárdico. Grandes vasos mediastínicos de trayecto y calibre normales. No se observa linfonodos mediastínicos aumentados de tamaño. Esqueleto torácico sin lesiones traumáticas ni infiltrativas evidentes.

IMPRESIÓN:
Leve engrosamiento bronquial bilateral, posiblemente de origen inflamatorio.